Descripción de hallazgos: Árbol traqueo bronquial principal permeable. No se observan focos de condensación ni nódulos de aspecto sospechoso. Persisten opacidades lineales, en vidrio esmerilado y reticulares periféricas en las bases pulmonares, que impresionan no haber progresado en comparación a estudio previo. No se observa derrame pleural. Grandes vasos mediastínicos de trayecto normal. El tronco de arteria pulmonar mide 24 mm de diámetro. Corazón de tamaño normal, no se observa derrame pericardico. Linfonodos hiliares y mediastínicos son de tamaño normal. No se observan lesiones traumáticas ni infiltrativas en esqueleto torácico.
Impresión: Sin evidencia de diseminación torácica. Signos de enfermedad pulmonar intersticial leve.